INFORME DE TC DE TÓRAX
HALLAZGOS: Vía aérea principal permeable. No se observa focos de condensación. Extensas opacidades reticulares pulmonares bilaterales, de predominio periférico y basal, asociadas a bronquiectasas y bronquiolectasias por tracción, que han aumentado significativamente respecto a estudio previo. Hay algunos quistes subpleurales pero no se observa panalización como el rasgo predominante. No se observa derrame pleural ni neumotórax. Grandes vasos mediastínicos de calibre conservado. Linfonodos mediastínicos levemente aumentados de tamaño. Corazón de tamaño conservado. Leve cantidad de líquido pericárdico. Pequeña hernia hiatal por deslizamiento. Imágenes focales hipodensas hepáticas, posiblemente quistes. Pequeña hernia diafragmática posterior derecha con contenido adiposo.
IMPRESIÓN: Enfermedad pulmonar difusa con fibrosis, con patrón tomográfico de posible UIP, hay franca progresión del compromiso respecto a estudio previo.